Tomografía computada de tórax

Hallazgos:
Árbol traqueo-bronquial principal permeable. Atelectasias bibasales, acompañadas de derrame pleural laminar bilateral. No se observa nódulos mayores de 3 mm. No se observan linfonodos mediastínicos aumentados de tamaño. Corazón de tamaño normal. Pericardio sin alteraciones. Grandes vasos mediastínicos de trayecto y calibre normales. Esqueleto torácico sin lesiones destructivas. Catéter venoso yugular izquierdo con extremo distal en aurícula derecha.

Impresión:
Atelectasias bibasales asociadas a derrame pleural laminar.